HALLAZGOS: Árbol traqueo-bronquial principal permeable. Pulmones sin imágenes sugerentes de condensación. Nódulos de 3 mm en el segmento anterior del LSD (imagen 120), dos nódulos subpleurales en el segmento lateral del lóbulo medio (imagen 143 y 151) y otro en el mismo lóbulo (imagen 178). No se identifica nódulos mayores de 5 mm. Pequeña atelectasia aislada basal izquierda. Superficies pleurales y pericárdicas sin alteraciones. Corazón de tamaño normal. Grandes vasos mediastínicos de trayecto y calibre normales. No se observa linfonodos mediastínicos aumentados de tamaño. Esqueleto torácico sin lesiones.
IMPRESIÓN DIAGNÓSTICA: Pequeños nódulos pulmonares inespecíficos.